Hallazgos: Vía aérea principal permeable. Focos de vidrio esmerilado periféricos bilaterales, algunos de morfología redondeada, que comprometen todos los lóbulos pulmonares, con predominio derecho y en las regiones basales. Se asocian a pequeños focos de condensación en los lóbulos inferiores. Bandas atelectásicas en la língula, lóbulos medio e inferiores. No se observa derrame pleural ni neumotórax. Grandes vasos mediastínicos de calibre normal. Corazón de tamaño normal. No se observa derrame pericárdico. No se identifican linfonodos mayores de 10 mm. No se aprecian lesiones óseas de carácter agresivo. Bazo de tamaño normal, con esplénulo de 14 mm.
Impresión: Neumonía multifocal, con patrón altamente sugerente de COVID-19.